HALLAZGOS:
Árbol tráqueo-bronquial principal permeable. Pulmones hipoinsuflados, sin imágenes de condensación. Persiste un nódulo pulmonar de 4 mm en el segmento apical del LSD, sin cambios respecto a examen previo. Superficies pleurales y pericardio sin alteraciones. Corazón de tamaño normal. Grandes vasos mediastínicos de trayecto y calibre normales. Persiste linfonodo prevascular de 10 mm, sin cambios respecto a examen previo. Esqueleto torácico sin lesiones.

IMPRESIÓN:
Nódulo pulmonar derecho, estable respecto a control previo. Linfonodo mediastínico superior levemente aumentado de tamaño, estable respecto a control previo.